TC de tórax
Descripción de hallazgos: Árbol tráqueo-bronquial principal permeable. Grandes vasos mediastínicos de trayecto y calibre normal. Se observan defectos de llene en ambas arterias interlobares, excéntricos y falta de representación de arterias de segmento basal posterior derecho y basal lateral izquierdo. Relación VD/VI menor a 1. Tronco de arteria pulmonar mide 26 mm. Pulmones bien insuflados, el lóbulo inferior derecho presenta una condensación hipodensa de base periférica, compatible con infarto pulmonar. Nódulo pulmonar mal definido de 9 mm en segmento lingular superior. Derrame pleural laminar derecho. No se observa linfonodos mediastínicos aumentados de tamaño. Corazón de tamaño normal. Lesiones líticas con componente de partes blandas y escleroticas , en cuerpos vertebrales de C2 a C5, en C12, costales, y en el esternon.
Impresión: Signos de tromnboembolismo pulmonar de ramas interlobares bilaterales, infarto pulmonar LID. Lesiones óseas costales , esternales y vertebrales. Nódulo pulmonar sospechoso en segmento lingular superior.